Informe de TC de tórax
Descripción de hallazgos: Se obtiene adecuado contraste a nivel de arteria pulmonar. No se observan defectos de llene sugerentes de trombosis. El diámetro de la arteria pulmonar es de calibre aumentado, mide 31 mm. La relación entre el diámetro del ventrículo derecho y el diámetro del ventrículo izquierdo es de 1, Aorta de trayecto y calibre normales con placas de ateroma calcificadas. Aumento del diámetro de aurículas. No observo linfonodos mediastinicos aumentados de tamaño. Tráquea y bronquios principales permeables. Bandas atelectásicas planas bibasales. Imágenes de aspecto cicatrizal y pequeños nódulos calcificados en ambos ápices. Nódulo de 8mm de aspecto inespecífico en el lóbulo medio. Engrosamiento pleural derecho de aspecto inespecifico. No se observa derrame pleural. Incidentalmente se observa hígado de menor tamaño, con bordes nodulares, con dos lesiones focales hipodensas en el lóbulo hepático derecho de 15 y 14mm no caracterizables con este examen. Bazo no visualizado, pequena imagen de partes blandas, que posiblemente corresponde a remanente. Riñones con lesiones focales hipodensas bilaterales. Vesícula con cálculos calcificados en su interior. En cortes abdominales superiores, hernia de pared abdominal supraumbilical, con contenido de tejido adiposo y asas de intestino delgado.
Impresión: Examen sin evidencias de tromboembolismo pulmonar. Los hallazgos descritos em ambos ápices pulmonares pueden corresponder a secuelas de TBC. Signos de hipertension pulmonar. Cardiomegalia. Signos de daño hepatico cronico. Dos lesiones focales hipodensas hepaticas y lesiones focales hipodensas renales bilaterales que podrian ser mejor caracterizadas com tomografia computada de abdomen y pélvis con contraste, com protocolo dirigido. Colelitiasis. Hernia de pared abdominal supraumbilical, con contenido de tejido adiposo y asas de intestino delgado.